TOMOGRAFÍA COMPUTADA DE TÓRAX

HALLAZGOS:
Árbol traqueo-bronquial principal permeable. Pulmones adecuadamente insuflados. Extensos focos de opacidades en vidrio esmerilado que comprometen todos los segmentos pulmonares, de predominio periférico, con algunos engrosamientos septales en patrón en empedrado. Focos condensantes hacia los segmentos superiores y basales posteriores de ambos lóbulos inferiores. El compromiso afecta entre 40-50% el volumen pulmonar total. Superficies pleurales y pericardio sin alteraciones. Corazón de tamaño normal. Grandes vasos mediastínicos de trayecto y calibre normales. Pequeñas calcificaciones parietales aórticas y de vasos supraaórticos. No se observan linfonodos mediastínicos ni axilares aumentados de tamaño. Esqueleto torácico sin lesiones infiltrativas ni traumáticas.

IMPRESIÓN:
Hallazgos tomográficos altamente sugerentes de neumonía por COVID-19. Ateromatosis aórtica y de vasos supraaórticos.